Hallazgos: Árbol tráqueo-bronquial principal permeable. Grandes vasos mediastínicos de trayecto y calibre normal. En el segmento basal posterior del lóbulo inferior derecho se observa nódulo espiculado que mide 26 x 22 x 19 mm, lo que se asocia a engrosamiento septal y nódulos en vidrio esmerilado de distribución centrolobulillar en los segmentos basales del lóbulo inferior derecho. Atelectasia subsegmentaria basal posterior derecha. Adenopatías con centro necrótico en el hilio pulmonar derecho, subcarinales de hasta 24 mm. que disminuyen de calibre levemente el bronquio intermediario. Derrame pleural laminar derecho. Nódulo pleural derecho de 13 mm. que puede corresponder a una adenopatía parietal. Corazón de tamaño normal. Lesiones líticas en los cuerpos vertebrales, algunas de las cuales se extienden hacia los pediculos, ubicadas a nivel de T7, T9, T11 y T12, esta última con importante aumento de partes blandas asociado. Lesión lítica expansiva que compromete acromion y espina escapular izquierda.
Impresión diagnóstica: Nódulo pulmonar basal derecho que puede corresponder a un primario. Adenopatías hiliares y mediastínicas secundarias. Signos de linfangitis carcinomatosa derecha. Metástasis óseas líticas vertebrales dorsales y a nivel escapular izquierdo.